Hallazgos:
Vía aérea principal permeable. No se observa focos de condensación. Dos nódulos sólidos de 5 y 3 mm en los segmentos superior y basal lateral del lóbulo inferior derecho, que no han variado. No han aparecido otros nódulos. No se observa derrame pleural. Aumento difuso de tamaño de la glándula tiroides. Grandes vasos mediastínicos permeables y de calibre normal. Corazón de tamaño normal, no se observa derrame pericárdico. No se identificaron lesiones óseas de carácter agresivo.

Impresión:
Dos pequeños nódulos del lóbulo inferior derecho, estables. Bocio difuso.